TC DE TÓRAX

HALLAZGOS:
Tráquea y árbol bronquial principal permeables. No se observa focos de consolidación. Se observa tres nódulos de hasta 2 mm en el segmento anterior del lóbulo superior derecho. Nódulo de 3 mm en el segmento basal lateral del lóbulo inferior izquierdo. Los nódulos no han cambiado de tamaño ni han aparecido nuevos. Enfisema paraseptal aislado de 6 mm en el lóbulo inferior derecho. Superficies pleurales lisas, sin derrame pleural. Grandes vasos mediastínicos de trayecto y calibre normales. No se observa linfonodos mediastínicos aumentados de tamaño. Corazón de tamaño normal.

IMPRESIÓN:
Nódulos pulmonares de naturaleza indeterminada. Estables.